TC de tórax

Hallazgos:
Examen con limitaciones técnicas por adquisición en espiración. La tráquea aparece prácticamente colapsada, con contenido mucoso ocupando parcialmente el lumen. Bronquios principales permeables. Pulmones disminuidos de volumen, con atelectasia pasiva compresiva prácticamente total de los lóbulos inferiores, engrosamiento de los septos interlobulillares en los lóbulos superiores, asociado opacidad en vidrio esmerilado, la cual puede atribuirse a la falta de insuflación. Derrame pleural bilateral extenso, con componente intracisural y áreas de loculación a derecha, en esta adquisición no contrastada no se reconocen masas pleurales. Aorta torácica de calibre conservado, con calcificaciones escasas, calcificación severa de arterias coronarias. Corazón aumentado de tamaño, dilatación del tronco de arteria pulmonar que mide 32 mm. Vía venosa yugular interna derecha, con extremo distal en vena cava superior. Sutura de alambre del esternón, consolidada. La porción evaluable del pericardio es fina, presentando escasa calcificaciones puntiformes.

Impresión:
Derrame pleural bilateral con signo de encapsulamiento a derecha. Cardiomegalia. Signos de edema pulmonar intersticial.